Informe de TC de tórax
Hallazgos: Vía aérea principal permeable. Engrosamiento difuso de las paredes bronquiales. No se observa focos de condensación ni nódulos pulmonares sospechosos. Atelectasia parcial del lóbulo inferior izquierdo y ascenso del hemidiafragma izquierdo. Derrame pleural laminar derecho y leve a izquierda. Superficie pleural lisa. Grandes vasos mediastínicos de calibre conservado. Calcificaciones parietales aórticas. Corazón de tamaño normal. Calcificaciones en arterias coronarias. No se observa derrame pericárdico. Linfonodos mediastínicos prevasculares, subaórticos, paratraqueales inferiores bilaterales y axilares bilaterales aumentados de tamaño hasta 26 mm en la región axilo- pectoral izquierda, con aumento de densidad de tejido adiposo que los rodea. Esqueleto torácico sin lesiones destructivas.
Impresión: Adenopatías mediastínicas y axilares bilaterales. Derrame pleural bilateral mayor a izquierda. Ateromatosis aortocoronaria.